TC de tórax

Hallazgos:
Árbol traqueo-bronquial principal permeable. Ascenso del hemidiafragma derecho. Pulmón derecho disminuido de volumen debido a escoliosis severa toraco-lumbar. No se observan imágenes de condensación, ni nódulos. Atelectasias subsegmentarias en el lóbulo inferior derecho y lóbulo medio. Superficies pleurales y pericárdicas sin alteraciones. Corazón de tamaño normal. Grandes vasos mediastínicos de trayecto y calibre conservado. Calcificaciones parietales del arco aórtico y arterias coronarias. No se observan linfonodos mediastínicos aumentados de tamaño. Escoliosis y espondilosis tóraco-lumbar. Sin lesiones traumáticas ni infiltrativas evidentes en el esqueleto torácico.

Impresión:
Atelectasias subsegmentarías en lóbulo medio e inferior derecho. Ateromatosis aorto-coronaria.